INFORME DE TC DE TÓRAX
HALLAZGOS: Se obtiene contraste adecuado de la arteria pulmonar y sus ramas, Pequeño defecto de llene en la arteria del segmento basal lateral del lobulo inferior derecho. El tronco de la arteria pulmonar se observa de calibre normal. Cámaras cardíacas de tamaño normal. Relación VD/VI menor a 1. Árbol tráqueo-bronquial principal permeable. Aorta de trayecto y calibre normal. Nodulo de 7 mm en el segmento medial del lobulo medio. No se observa derrame pleural. No se observa linfonodos mediastínicos aumentados de tamaño.
IMPRESIÓN: Imagen compatible con tromboembolismo pulmonar segmentario. Nodulo pulmonar de naturaleza indeterminada en el lobulo medio.